Informe de TC de tórax

Descripción de hallazgos:
Tráquea y bronquios principales permeables. Han aumentado significativamente de tamaño la mayoría de los nódulos pulmonares bilaterales, p.ej., en el segmento medial del lóbulo medio se observa una masa de 52 que previamente medía de 21 mm, presenta centro casi completamente hipodenso, de aspecto necrótico y otro nódulo del segmento anterior del lóbulo superior izquierdo que mide 9 mm previamente medía 4 mm. La masa hiliar derecha ha disminuido de tamaño, mide 34 mm en el plano axial versus de 42 mm en el examen previo, engloba las estructuras broncovasculares del hilio y se introduce en el lumen de la vena pulmonar superior, aunque en menor extensión en examen previo, ya que alcanzaba la aurícula derecha. También hay leve disminución del compromiso intersticial asociado del pulmón derecho. Leve derrame pleural derecho, de menor cuantía. Grandes vasos del mediastino permeables. Corazón de tamaño normal, no se observa derrame pericárdico. Pequeñas adenopatías retrotraqueales e hiliares derechas sin cambios. Reservorio de quimioterapia pectoral subcutáneo derecho, con extremo distal de catéter en vena cava superior. No se observa lesiones óseas destructivas.

Impresión:
Aumento de tamaño de los nódulos pulmonares bilaterales. Disminución de tamaño de la masa hiliar derecha, el compromiso tumoral endovascular de la vena pulmonar superior derecha y del derrame pleural derecho.